Tomografía computada de tórax

Hallazgos:
Examen técnicamente adecuado, con buena opacificación de la arteria pulmonar y sus ramas. No se observan defectos de llene en el árbol de la arteria pulmonar compatibles con trombos. Tronco de la arteria pulmonar de 25 mm de diámetro. Cardiomegalia con relación VD/VI < 1. Ateromatosis coronaria. Grandes vasos mediastínicos de calibre normal. Placas parietales calcificadas en la aorta, arco aórtico y en el origen de ambas arterias subclavias, que no determinan estenosis significativa. No se observan linfonodos mediastínicos aumentados de tamaño. Linfonodos hiliares derechos calcificados. Superficies pleurales y pericardio sin alteraciones. Árbol traqueo-bronquial principal permeable. Opacidades parenquimatosas en vidrio esmerilado de predominio periférico, las que comprometen todos los lóbulos pulmonares, algunas de ellas condensantes más acentuados en ambas bases. Nódulo hipodenso en el lóbulo tiroideo derecho de 11 mm. Espondilosis dorsal. No se observan lesiones óseas de aspecto traumático o agresivo. Nódulo mamario izquierdo de 15 mm

Impresión diagnóstica:
Examen sin hallazgos sugerentes de tromboembolismo pulmonar. Tomografía compatible con neumonía con patrón típico para COVID-19. Cardiomegalia. Ateromatosis aortocoronaria y en el origen de las arterias subclavias bilaterales. Nódulo en el lóbulo tiroideo derecho. Nódulo mamario izquierdo. Se sugiere estudio dirigido. Espondilosis dorsal.